HALLAZGOS:
Árbol tráqueo bronquial principal permeable. No se observan focos de condensación. Leve enfisema paraseptal apical, sin cambios. Persisten opacidades nodulares periféricas y subpleurales bilaterales, la mayor de ellas en el segmento superior del lóbulo inferior derecho de 5 mm (Imagen 121), sin cambios, con respecto a estudio previo. No se observan nódulos sospechosos. Persiste tenue patrón en mosaico de los nódulos inferiores, con atrapamiento aéreo en adquisición en espiración, sin cambios significativos. Superficie pleural normales, sin derrame. Corazón de tamaño normal. No se observa derrame pericárdico. Grandes vasos mediastínicos de calibre y trayecto normales. Placas de ateroma calcificadas aórticas y de arterias coronarias. No se observa linfonodos mediastínicos aumentados de tamaño. Esqueleto torácico sin lesiones traumáticas ni infiltrativas evidentes.

IMPRESIÓN:
Pequeños nódulos pulmonares bilaterales, sin cambios. Leve enfisema pulmonar. Signos sugerentes de obstrucción de la vía aérea distal. Ateromatosis aórtica y de arterias coronarias.